Informe de TC de tórax

Hallazgos:
Examen técnicamente suficiente, con buena opacificación de la arteria pulmonar y sus ramas principales. No se observan defectos de llenado sugerentes de trombos. Tronco arteria pulmonar mide 22 mm. Artefacto de flujo en cavidades derechas y tronco arteria pulmonar. Aorta torácica de calibre normal, con pequeñas placas cálcicas aórticas y en el origen de troncos supraaórticos. Cámaras cardíacas de tamaño conservado, con adecuada relación ventricular. Leve derrame pericárdico. Pequeña adenopatía epipericárdica izquierda de 5 mm (previo 2 mm). No se observan otros linfonodos mediastínicos aumentados de tamaño. Derrame pleural laminar derecho. Árbol traqueo-bronquial principal permeable. Se mantiene los cambios postquirúrgicos a izquierda y se ha agregado cambios postquirúrgicos en el lóbulo superior derecho. Tejido de partes blandas en relación al plano de la sutura del lóbulo superior derecho de hasta 13 mm de grosor. Tejido de partes blandas de 6 mm de espesor en relación al plano de sutura del lóbulo inferior izquierdo, sin cambios. No se observa imágenes de condensación. Nódulo pericisural derecho de 3 mm (previo 1 mm) (imagen 86). Han aparecido nódulos sólidos subpleural apical derecha de 7 mm (imagen 80) y otro de 3 mm (imagen 87), y en el segmento basal lateral del lóbulo inferior derecho (imagen 156) de 5 mm. No es evidente pequeño nódulo lingular inferior en este estudio. Signos de hiperplasia tímica, sin cambios. Reservorio de quimioterapia prepectoral izquierdo, con extremo distal insinuado vena cava superior. Destaca disminución de calibre del tronco braquiocefálico derecho y de la vena innominada distal, así como del tercio proximal de la vena cava superior. Esqueleto torácico sin evidencia de lesiones de aspecto agresivo. Secuela de fractura del sexto arco costal izquierdo.

Impresión:
Sin evidencia tromboembolismo pulmonar. Estenosis venosa central en relación a la confluencia de tronco braquiocefálico derecho y vena innominada con extensión a la vena cava superior. Aparición de nuevos nódulos pulmonares y aumento de tamaño de uno pericisural a derecha. Pequeña adenopatía epipericárdica izquierda. Derrame pleural laminar derecho. Leve derrame pericárdico.